Hallazgos: Adecuado contraste de la arteria pulmonar y sus ramas, no se identificaron defectos de llenado que sugieran trombos. Tronco arterial pulmonar de calibre normal. Corazón de tamaño normal, con aumento de grosor de la pared del VI. Calcificación del anillo mitral. No se observa derrame pericárdico. Calcificaciones coronarias. Aorta torácica permeable y de calibre conservado, con calcificaciones parietales y en troncos supraaórticos. Sonda enteral avanzada a abdomen. Derrame pleural laminar izquierdo. No se observan linfonodos mayores de 10 mm. Vía aérea principal permeable. Tubo traqueal a 34 mm de la carina. La distribución y extensión del compromiso pulmonar vista en examen previo permanece similar, sin embargo, ha aumentado el componente de condensación, afectando ésta en casi la totalidad a los lóbulos inferiores. Catéter central derecho con extremo distal insinuado en aurícula derecha. No se observan lesiones óseas de carácter agresivo.
Impresión: Aumento del componente condensante del compromiso pulmonar bilateral. Sin evidencia de tromboembolismo pulmonar. Hipertrofia ventricular izquierda. Ateromatosis aortocoronaria.